Informe de TC de tórax

Descripción de hallazgos:
Arbol traqueobronquial principal permeable. No se observan focos de condensación. Grandes vasos mediastínicos de calibre y trayecto conservados Esófago torácico de trayecto conservado. No se identifican colecciones adyacentes signos de neumomediastino ni evidencias de filtración del medio de contraste oral, el cual se visualiza principalmente en el fondo gástrico y segunda porción del duodeno. Leve derrame pleural izquierdo. Atelectasias subsegmentarias bibasales. Aumento de tamaño difuso del lóbulo tiroideo izquierdo, con extensión intratorácica, y desviación traqueal, sin cambios respecto a estudio previo. No se observan adenopatías mediastínicas Cardiomegalia. Ateromatosis calcificada de aorta. Clips quirúrgicos en el lecho vesicular. Incidentalmente se identifica un nódulo suprarrenal derecho de 6 mm, con densidad adiposa, sugerente de mielolipoma. En el tercio superior del riñón derecho, se identifica una imagen nodular exofitica isodensa, de 20 mm, no caracterizable en este estudio. Cambios degenerativos de la columna dorsal. HALLAZGOS: Examen sin signos de perforación esofágica actual. Leve derrame pleural izquierdo y atelectasias subsegmentarias bibasales. Gran bocio izquierdo, con extensión intratorácica, sin cambios. Nódulo suprarenal derecho, sugerente de mielolipoma. Imagen isodensa renal derecha, de naturaleza indeterminada, que se sugiere estudiar en forma dirigida.